Tomografía computada de tórax
Hallazgos: Árbol traqueo-bronquial principal permeable. Tubo endotraqueal en posición baja, a 8 mm de la carina, insinuándose en bronquio fuente principal derecho. Focos de condensación atelectásicos en ambos lóbulos inferiores. Superficies pleurales y pericardio sin alteraciones. Corazón de tamaño normal. Grandes vasos mediastínicos de trayecto y calibre normales. No se observan linfonodos mediastínicos aumentados de tamaño. Esqueleto torácico sin lesiones. Focos de enostosis en cabeza humeral izquierda.
Impresión diagnóstica: Focos de condensación atelectásicos en ambos lóbulos inferiores.